Tomografía computada de tórax
Hallazgos: Tráquea y bronquios permeables, de calibre conservado. Nódulo de 6 mm en el segmento lateral del lóbulo inferior izquierdo. Nódulo de 3 mm en este mismo segmento. No se observan focos de condensación. Superficies pleurales normales. Grandes vasos de trayecto y calibre normal. Corazón de tamaño normal. Pericardio sin alteraciones. No se observan linfonodos mediastínicos aumentados de tamaño.
Impresión diagnóstica: Pequeños nódulos pulmonares basales izquierdos de naturaleza indeterminada. Se sugiere controlar.